Hallazgos: Árbol traqueo-bronquial principal permeable. Secreciones en el bronquio fuente izquierdo. Atelectasias subsegmentarias bibasales y atelectasia parcial del lóbulo medio. Pulmones sin imágenes de condensación. Ascenso del hemidiafragma derecho. Persisten nódulos en vidrio esmerilado en el segmento apical del LSD de 6 y 9 mm (imagen 31 y 48), en el segmento superior del LID de 7 mm (imagen 74) y otros más pequeños de similares características, sin cambios respecto a estudio previo. Superficies pleurales y pericardio sin alteraciones. Corazón de tamaño normal. Ateromatosis calcificada aórtica leve. Grandes vasos mediastínicos de trayecto y calibre normales. Persisten los linfonodos paratraqueales bilaterales y subcarinales de hasta 8 mm e hiliar derecho de 7 mm, vistos en el estudio previo. Cambios degenerativos en columna dorsal. Nódulo tiroideo de 24 mm en el lóbulo izquierdo, sin cambios respecto a estudio previo. Reservorio en región pectoral izquierda con catéter con extremo distal en vena innominada.
Impresión diagnóstica: Examen sin cambios significativos respecto a estudio previo